Informe de TC de tórax

Hallazgos:
Tráquea y bronquios principales permeables. Pulmones bien insuflados, sin imágenes de condensación. Granuloma calcificado derecho de 3 mm en el LSD. Nódulo en el plano de la cisura menor de 6 mm. Grandes vasos mediastínicos de trayecto y calibre normales. No se observa derrame pleural ni neumotórax. No se observan adenopatías mesentéricas, hiliares ni parietales. Corazón de tamaño normal. No se observa derrame pericárdico.

Impresión:
Nódulo pulmonar derecho de naturaleza indeterminada